TC de tórax

Descripción de hallazgos:
Focos de condensación cavitados en el segmento apico posterior del lóbulo superior derecho, segmento anterior y língula asociado a dilatación, distorsión bronquial y disminución de volumen pulmonar. También se observan focos de menor tamaño en el segmento superior del lóbulo inferior izquierdo y bronquios de pared engrosada y con infiltrado peribronquial. En el pulmón derecho no se observan focos de condensación. Leve imágenes de enfisema pulmonar de predominio en las regiones superiores. Superficies pleurales normales. Leve dilatación de aorta ascendente con un diámetro máximo de 4.3 cm. Ateromatosis aórtica. Corazón de tamaño normal. Linfonodo subcarinal levemente aumentado de tamaño. Glándulas suprarrenales normales. En los cortes de abdomen destaca colelitiasis y una adenopatía perigástrica, esta última de 1.3 cm. Llama la atención engrosamiento de la pared gástrica, que no puedo definir si es sólo por falta de distensión o una lesión parietal, lo que se sugiere evaluar dirigidamente. En el duodeno se aprecia una formación nodular de 12 mm, hipodensa que puede corresponder a un lipoma.

Impresión:
Las alteraciones visualizadas en el parénquima pulmonar son compatibles con una tuberculosis activa. Enfisema pulmonar. Leve dilatación aórtica y ateromatosis. Aparente engrosamiento de la pared gástrica que se sugiere evaluar en forma dirigida si clínicamente se justifica. Adenopatía perigástrica. Posible lipoma duodenal Colelitiasis.